Descripción de hallazgos: Vía aérea principal permeable. No se observa imágenes de condensación ni nódulos sospechosos. Atelectasia parcial de ambos lóbulos inferiores. Leve derrame pleural derecho y laminar izquierdo. Corazón de tamaño normal. Ateromatosis cálcica de vasos coronarios. Leve dilatación de la aorta ascendente de hasta 41 mm. Normal calibre del resto de los grandes vasos mediastínicos. Ateromatosis aórtica y de vasos supraaórticos. Adenopatía paracardíaca derecha de 6 mm. Calcificación de linfonodo interlobar izquierdo. No se observan lesiones óseas traumáticas ni destructivas. Ascenso del hemidiafragma derecho. Catéter venoso yugular derecho, con extremo distal en vena cava superior. Pequeña hernia hiatal.
Impresión: Leve derrame pleural derecho y laminar izquierdo. Adenopatía paracardíaca derecha. Leve dilatación de la aorta ascendente. Ateromatosis aortocoronaria y de vasos supraaórticos. Pequeña hernia hiatal.